Informe de TC de tórax

Descripción de hallazgos:
Vía aérea central permeable. No se identifican focos de condensación ni nódulos sospechosos. Áreas de fibrosis de distribución periférica, de predominio basal, con gradiente ápico basal, caracterizados por la presencia de patrón reticular asociado a bronquiolectasias por tracción y panalización. Áreas parcheadas de esmerilado en relación al sitio de fibrosis antes mencionados. Leve enfisema paraseptal en lóbulos superiores. Superficies pleurales y pericardio sin alteraciones. Corazón de tamaño normal. Grandes vasos mediastínicos de trayecto y calibre conservados. No se identifican linfonodos mediastínicos mayores de 10 milímetros. Esófago sin alteraciones. Esqueleto óseo torácico sin lesiones óseas de aspecto agresivo. Pared torácica sin hallazgos significativos. En las porciones visibles del abdomen se identifica lesión de aspecto quístico en el segmento II de 15 mm.

Impresión:
Enfermedad pulmonar intersticial difusa, con patrón compatible con neumonía intersticial usual. Enfisema pulmonar leve.